Tomografía computada de tórax
Hallazgos: Árbol traqueo-bronquial principal permeable. No se observan focos de condensación. Dos imágenes nodulares, una de forma poligonal periférica de base pleural en segmento apico-posterior del LSI, de 7 mm y otra de aspecto sólido de 7 mm en segmento superior del LII, ambas sin cambios respecto a estudio previo. Corazón de tamaño normal. Ateromatosis coronaria. Superficies pleurales y pericardio sin alteraciones. Aorta ascendente aumentada de calibre, mide 47 mm. Calcificaciones parietales a nivel del cayado aortico. El tronco de la arteria pulmonar se encuentra en límite normal superior, mide 29 mm. Resto de grandes vasos mediastínicos de trayecto y calibre normales. No se observan linfonodos mediastínicos, supraclavicuales ni axilares aumentados de tamaño. Esqueleto torácico sin lesiones de carácter agresivo.
Impresión diagnóstica: Nódulos pulmonares de naturaleza indeterminada, estables. Dilatación de la aorta ascendente y tronco de la arteria pulmonar. Ateromatosis aorto-coronaria.